TC de tórax
Hallazgos: Árbol traqueo-bronquial principal permeable. Bronquiectasias cilíndricas en lóbulos inferiores, mayor a derecha. Se han resuelto los focos de condensación, en su lugar persisten algunas opacidades en vidrio esmerilado parcheadas y bandas pleuroparenquimatosas, mayores en las bases. Opacidades reticulares peribroncovasculares asociadas a bronquiolectasias por tracción en el lóbulo inferior derecho, mayores en el segmento superior. Pequeños nódulos calcificadas derechos benignos. Superficies pleurales y pericardio sin alteraciones. Corazón de tamaño normal. Grandes vasos mediastínicos de trayecto y calibre normales. Ateromatosis cálcica aórtica coronaria y de vasos supraaórticos. No se observan linfonodos mediastínicos aumentados de tamaño. No se observan lesiones óseas aspecto agresivo. Lesión focal hepática hipodensa en el lóbulo izquierdo, sin cambios.
Impresión: Importante mejoría del compromiso pulmonar bilateral, según lo descrito, concordante con la evolución de una neumonía por covid 19, con algunas áreas de fibrosis peribroncovascular en el lóbulo inferior derecho. Ateromatosis aórtica y coronaria.